Tomografía computada de tórax
Hallazgos: Árbol tráqueo-bronquial principal permeable. Pulmones sin imágenes de condensación. Nódulos pulmonares sólidos bilaterales de hasta 6 mm, algunos subpleurales. Atelectasias subsegmentarias en língula y lóbulo medio. No se observa derrame pleural. No se observa linfonodos mediastínicos aumentados de tamaño. Corazón de tamaño normal. Grandes vasos mediastínicos de trayecto y calibre normales. Calcificaciones parietales aórticas y coronarias. Tiroides de aspecto heterogéneo, posiblemente nodular.
Impresión diagnóstica: Nódulos pulmonares bilaterales de naturaleza indeterminada. Ateromatosis cálcica aórtica y coronaria.